HALLAZGOS:
Árbol traqueo-bronquial principal permeable. Pulmones adecuadamente insuflados, sin imágenes de condensación ni nódulos. Opacidades reticulares en zonas de decúbito, posiblemente hipoventilatorias. Superficies pleurales y pericardio sin alteraciones. Corazón de tamaño normal. Grandes vasos mediastínicos de trayecto y calibre normales. Tronco de la arteria pulmonar de 26 mm de diámetro. No se observan linfonodos mediastínicos aumentados de tamaño. Esqueleto torácico sin lesiones. En cortes de abdomen se identifica un quiste hepático de 72 x 58 mm.

IMPRESIÓN:
Examen sin hallazgos patológicos.